Hallazgos: Árbol traqueo-bronquial principal permeable. Campos pulmonares sin imágenes de condensación ni nódulos. Opacidades reticulares bibasales posteriores, que pueden ser producidas por decúbito. Imagen cistoidea basal derecha de 8.8 mm. Superficies pleurales y pericardio sin alteraciones. Corazón de tamaño normal. Grandes vasos mediastínicos de trayecto y calibre normales. Ateromatosis cálcica del arco aortico y aorta descendente. No se observan linfonodos mediastínicos aumentados de tamaño. Esqueleto torácico sin lesiones traumáticas ni infiltrativas evidentes.
Impresión: Opacidades reticulares bibasales, que pueden ser producidas por decúbito. Ateromatosis cálcica del arco aortico y aorta descendente.